Tomografía computada de tórax

Hallazgos:
Árbol traqueobronquial principal permeable. Parénquima pulmonar sin imágenes de condensación ni nódulos sospechosos. Persisten las bandas atelectásicas basales derechas que se extienden hasta el segmento superior del LID. Superficies pleurales sin alteraciones. Ha disminuido el espesor del tejido con densidad de partes blandas del mediastino anterior manteniendo su extensión, contacta desde la vena braquiocefálica izquierda hasta el tejido adiposo epipericárdico derecho. El espesor máximo en el eje axial actual es 22 mm (antes 29 mm), medido a nivel del tronco arteria pulmonar. Las adenopatías mediastínicas también impresionan haber disminuido de tamaño, identificando un eje menor máximo de 10 mm en las adenopatías paraaórticas. No se observa adenopatías hiliares ni axilares. Corazón de tamaño normal. Grandes vasos mediastínicos de trayecto normal. Disminución del diámetro de la vena yugular interna izquierda, de similar grado. No se aprecia lesiones óseas traumáticas ni destructivas. Catéter venoso central derecho con extremo en vena cava superior. Aumento difuso de tamaño de la glándula tiroides.

Impresión:
Disminución de tamaño de la masa mediastínica anterior y de las adenopatías mediastínicas conocidas. Resto sin cambios.